TOMOGRAFÍA COMPUTADA DE TÓRAX
DESCRIPCIÓN DE HALLAZGOS: Tráquea y bronquios principales permeables. Aumento de las imágenes de retículo y vidrio esmerilado periférico subpleural bilateral, de predominio superior, , con aisladas bronquiolectasias por tracción y zonas de respeto subpleural. Se han sumado pequeños focos de condensación lobulillar aleatorias y otras de distribución peribroncovascular y pequeñas opacidades pseudonodulares. No se identifica aparición de áreas de panalización. No hay derrame pleural ni engrosamientos pleurales. Grandes vasos mediastínicos de trayecto y calibre habitual. Ateromatosis cálcica y no cálcica aórtica leve, sin cambios Corazón de tamaño normal, no se identifica derrame pericárdico. Tronco de la arteria pulmonar mide 25 mm. No se observa linfonodos mediastínicos aumentados de tamaño, persiste linfonodo prominente en cadena paratraqueal derecha de 7 mm en eje corto. No han aparecido lesiones de aspecto agresivo. Secuela de fractura del cuerpo esternal.
IMPRESIÓN: Aumento de las alteraciones pulmonares cuyas caracteristicas sugieren NSIP/COP, compatible con toxicidad pulmonar por fármacos .